TC de tórax

Hallazgos:
Árbol traqueo-bronquial principal permeable. No se observa foco de condensación ni nódulos sospechosos. Fina banda atelectásica en lóbulo medio, sin cambios. No se observa derrame pleural ni pericárdico. Corazón de tamaño normal. Grandes vasos mediastínicos de calibre conservado. No se observan linfonodos mediastínicos mayores de 10 mm. Pequeños nódulos tiroideos bilaterales, menor de 5 mm. Esqueleto torácico no se observan lesiones óseas destructivas.

Impresión diagnóstica:
Sin evidencia de diseminación torácica. Pequeños nódulos tiroideos.